Hallazgos: Vía aérea principal permeable. No se observa focos de condensación. Persisten nódulo mixto parcialmente calcificado de 5 mm en el segmento apical del lóbulo superior derecho (imagen 50). No han aparecido nuevos nódulos. No se observa derrame pleural. Grandes vasos del mediastino permeables y de calibre normal. Corazón de tamaño normal. Linfonodos mediastínicos de tamaño normal. Engrosamiento parietal asimétrico del esófago distal, posiblemente en contexto de diagnóstico de referencia. Esqueleto torácico sin lesiones destructivas.
Impresión: Nódulo pulmonar derecho sin cambios.